Informe de TC de tórax

Descripción de hallazgos:
Aorta torácica de calibre y trayecto conservados, sin imágenes de disección ni engrosamiento parietal de aspecto inflamatorio. Extensas placas de ateromas parcialmente calcificadas, con compromiso desde el arco aórtico hacia distal, con algunas de ellas vulnerables, ulceradas en el arco aórtico y en segmento proximal de la aorta descendente. Una de las placas se asocia a densidad parietal sugerente de un pequeño hematoma. Tronco de la arteria pulmonar dilatada, mide hasta 35 mm. Corazón aumentado de tamaño, a expensas de cámaras cardíacas izquierdas. No se observa derrame pericárdico. Placas de ateroma calcificadas en arterias coronarias. Adenopatías mediastínicas paratraqueales superiores bilaterales y paratraqueal inferior derecha de hasta 11 mm. Moderado derrame pleural derecho y de leve cuantía a izquierda. Árbol traqueo-bronquial principal permeable. Engrosamiento bronquial bilateral. Focos de condensación - atelectasia en segmentos basales de ambos lóbulos inferiores y otro foco de condensación en segmento basal posterior del lóbulo superior derecho, asociado a tenues opacidades en vidrio esmerilado, que compromete todo los nódulos pulmonares. Engrosamiento septal liso bilateral. En el esqueleto torácico no se observan lesiones óseas destructivas. Cambio degenerativos dorsales. Bocio tiroideo con lóbulo tiroideo izquierdo aumentado de tamaño. Quistes hepáticos de aspecto simple de hasta 17 mm.

Impresión diagnóstica:
Extensa ateromatosis aórtica asociado a algunas placas ateromatosas vulnerables, algunas ulceradas, una de las cuales se asocia a densidad sugerente de pequeño hematoma mural en el aspecto proximal de la porción descendente (B). Focos de condensación-atelectasias y opacidades en esmerilado vidrio, que puede estar en contexto del cuadro inflamatorio - Infeccioso, o congestión. Patrón atípico para neumonía por COVID 19. Cardiomegalia. Ateromatosis coronaria. Engrosamiento intersticial compatible con signos de congestión pulmonar. Signos de hipertensión pulmonar. Moderado derrame pleural derecho y leve a izquierda. Adenopatías mediastínicas. Bocio tiroideo. Quistes hepáticos de aspecto simple.